TC de tórax

Antecedentes:
Neumonía complicada. Derrame pleural.

Hallazgos:
Moderado derrame pleural izquierdo loculado, que ocupa principalmente la región posterolateral e inferior del hemitórax derecho. Se asocia a engrosamiento pleural mal definido que impresiona de contorno liso. El lóbulo inferior derecho presenta extensa condensación y disminución de volumen. En su espesor se observan áreas de menor densidad de aspecto necrótico, la mayor de ellas de 6 cm con algunas burbujas en su interior y otro foco de necrosis hacia posterior de menor tamaño, de 20 mm. Atelectasia en el lóbulo medio. En la región central medial del lóbulo inferior derecho se observa una área de leve menor densidad que se extiende hasta la región del hilio. Los bronquios hiliares, particularmente el bronquio intermedio se observa de pared moderadamente engrosada en forma concéntrica. Adenopatías mediastínicas de hasta 20 mm de eje menor, una de ellas paratraqueal derecha heterogénea y podría tener focos de necrosis en su espesor. Grandes vasos y corazón de tamaño normal. Aterosclerosis aórtica y coronaria. Placas de ateroma gruesas de morfología irregular en la aorta descendente. Secreciones en el bronquio fuente derecho. Enfisema pulmonar de predominio centrolobulillar. Opacidades peribronquiales en el lóbulo superior izquierdo, particularmente en la língula, de aspecto inflamatorio. No se observa derrame pleural en el lado izquierdo. Lesión lítica del cuerpo vertebral de L1 posterior y central sin esclerosis. Adenopatías retrocrurales de hasta 10 mm. Adenopatías en la cadena mamaria derecha. Nódulo suprarrenal derecho de 15 mm. Nódulo suprarrenal izquierdo de 5,2 cm, ovalado, heterogéneo con uso de contraste endovenoso.

Impresión:
Derrame pleural derecho tabicado, posiblemente un empiema pleural. Extensa condensación del lóbulo inferior derecho con signos de necrosis. Hallazgos concordantes con una lesión neoplásica subyacente en el LID. Adenopatías hiliares y mediastínicas. Nódulos suprarrenales, el izquierdo de aspecto neoplásico. Lesión lítica del cuerpo vertebral de L1